TC de tórax

Descripción de hallazgos:
Árbol traqueo-bronquial principal permeable. Parénquima pulmonar sin imágenes de condensación ni nódulos sospechosos. No se observa derrame pleural. Pericardio sin alteraciones. Corazón y grandes vasos mediastínicos sin alteraciones. Linfonodos mediastínicos de tamaño conservado. No se observa lesiones óseas destructivas. Hernia diafragmática posterior derecha, que contiene parénquima hepático.

Impresión:
Estudio sin evidencias de diseminación torácica de primario conocido.